Informe de TC de tórax
Hallazgos: Vía aérea principal permeable. No se observan focos de condensación. Opacidades en banda de aspecto atelectásico bibasales. No se identifica nódulos pulmonares ni derrame pleural. Grandes vasos mediastínicos de calibre normal. Placas de ateroma calcificadas y no calcificadas parietales aórticas. Corazón de tamaño normal, no se observa derrame pericárdico. No se identificaron adenopatías ni lesiones óseas de carácter agresivo. Aumento difuso de tamaño de la glándula tiroides. Masa hipodensa de contorno lobulado en la cabeza del páncreas, asociada a leve dilatación de la vía biliar intra y extrahepática, concordante con el antecedente clínico. Dilataciones aneurismáticas parcialmente calcificadas en los segmentos medio y distal de la arteria renal derecha, la mayor en el hilio, de aproximadamente 25 mm.
Impresión: Sin evidencias de diseminación torácica. Ateromatosis aórtica. Bocio difuso. Masa pancreática de aspecto neoplásico. Aneurismas de arteria renal derecha.